Informe de TC de tórax

Hallazgos:
Árbol traqueo-bronquial principal permeable. No se observan imágenes de condensación ni nódulos sospechosos. Atelectasias subsegmentarias del lóbulo inferior izquierdo. Mínimo derrame pleural izquierdo. Pericardio sin alteraciones. Corazón con hipertrofia de VI. Grandes vasos mediastínicos de calibre normales. No se observan linfonodos mediastínicos aumentados de tamaño. Moderada ascitis. Hígado cirrótico.

Impresión diagnóstica:
Atelectasias subsegmentarias del lóbulo inferior izquierdo. Mínimo derrame pleural izquierdo.